Descripción de hallazgos: Tráquea y bronquios principales permeables. Cambios quirúrgicos de trasplante pulmonar derecho. Extensa fibrosis del pulmón izquierdo. No se observa focos de condensación ni nódulos pulmonares de carácter sospechoso. Han aparecido pequeñas densidades centrolobulillares periféricas en el segmento posterior del lóbulo superior derecho. Muy tenue atenuación en mosaico del pulmón derecho, sin atrapamiento aéreo significativo. Líquido laminar pleural derecho. Grandes vasos mediastínicos permeables. Dilatación del tronco arteria pulmonar, mide 31 mm, así como sus ramas principales a derecha. Trombo calcificado en la arteria pulmonar izquierda, sin variaciones. Calcificaciones parietales aórticas. Aumento de tamaño de la aurícula izquierda. No se observa derrame pericárdico. No se observa adenopatías. Esclerosis y acuñamientos vertebrales dorsales y lumbares múltiples, con preservación del muro posterior vertebral. Secuelas de fracturas del manubrio y del cuerpo esternal y de arcos costales derechos. Hernia hiatal.
Impresión: Control de trasplante pulmonar derecho. Signos de bronquiolitis del lóbulo superior derecho. Resto sin variaciones.